Informe de TC de tórax
Descripción de hallazgos: Examen limitado parcialmente por artefacto de movimiento respiratorio, que degrada la calidad de la imagen. Árbol tráquea y bronquios principales derechos permeables. Pulmón derecho adecuadamente insuflado, sin imágenes de condensación ni nódulos sospechosos. Se identifica atelectasia del lóbulo superior izquierdo, secundaria a una masa hiliar que capta contraste, con centro hipodenso, de aproximadamente 35 x 35 x 28 mm que determina amputación del origen del bronquio del lóbulo superior izquierdo. Se asocia a una masa pulmonar algo más periférica de 45 mm aprox, cuyos límites se confunden con el parénquima atelectásico y la masa central. En el mediastino adyacente se identifican otras imágenes nodulares de similares características, todas compatibles con implantes ganglionares. La masa descrita en relación al hilio determina además, disminución de calibre de las venas pulmonares izquierdas, las que presentan flujo filiforme. Leve derrame pleural izquierdo, sin engrosamiento pleural asociado. Corazón de tamaño en límite normal alto. Ateromatosis de arterias coronarias. Pericardio sin aletraciones. Aumento de calibre del tronco de la arteria pulmonar, mide hasta 32 mm. Grandes vasos mediastínicos de trayecto y calibre normales. Ateromatosis aórtica y de troncos supraaórticos. Adenopatías mediastínicas e hiliares bilaterales. Esqueleto torácico sin lesiones traumáticas ni infiltrativas evidentes. Cambios degenerativos de la columna dorsal. Lesión focal hepática hipovascular de 25 mm en el segmento IV A. No se visualiza el riñón derecho. Imagen de aspecto quístico de 45 mm en el riñón izquierdo. Hernia hiatal por deslizamiento. Nódulo hipodenso en el istmo tiroideo.
Impresión diagnóstica: Masa pulmonar con compromiso central hiliar izquierdo, de aspecto neoplásico, que determina atelectasia completa del LSI Adenopatias hiliares y mediastínicas bilaterales. Leve derrame pleural izquierdo. Lesión focal hepática. Dilatación del tronco de la arteria pulmonar. Ateromatosis aorto-coronaria y de troncos supraaórticos.